TC de tórax

Hallazgos:
Árbol traqueo-bronquial principal permeable. Pulmones sin imágenes de condensación. Opacidad nodular de 3 mm en el segmento posterior del lóbulo superior derecho (imagen 93), que pudiera corresponder a impactación mucosa. Nódulo pulmonar basal izquierdo calcificado, benigno. No se observan otros nódulos pulmonares. Superficies pleurales y pericardio sin alteraciones. Corazón de tamaño normal. Grandes vasos mediastínicos de trayecto y calibre normales. No se observa linfonodos mediastínicos ni hiliares pulmonares mayores de 10 mm. Esqueleto torácico sin lesiones infiltrativas ni destructivas evidentes. Nódulos tiroideos bilaterales y gruesas calcificaciones a izquierda. Se identifican algunos linfonodos cervicales inferiores y paratraqueales superiores izquierdos con calcificaciones.

Impresión:
Nódulos tiroideos bilaterales.